HALLAZGOS: Árbol traqueo-bronquial principal permeable. Bandas lineales en lóbulo medio y LID de aspecto residual. No se observan focos de condensación ni nódulos mayores de 3 mm. Nódulos calcificados bilaterales de hasta 2 mm en lóbulos inferiores. Superficies pleurales y pericardio sin alteraciones. Corazón de tamaño normal. Prótesis valvular aórtica y mitral. Grandes vasos mediastínicos de trayecto y calibre normales. Ateromatosis aórtica. No se observan linfonodos mediastínicos aumentados de tamaño. Linfonodo hiliar izquierdo aumentado de tamaño, sin cambios al comparar con tomografía del año 2014. Alambres de estereotomía contínuos. Electrodos epicárdicos. Hemangioma en cuerpo vertebral de T10 y L1.
IMPRESIÓN: Sin hallazgos sugerentes de nódulo pulmonar sospechoso. Aterosclerosis aórtica.